TOMOGRAFÍA COMPUTADA DE TÓRAX
HALLAZGOS: Tráquea y bronquios permeables, de calibre conservado. No se observan focos de condensación ni nódulos sospechosos. Banda atelectásica subsegmentaria-cicatricial en el lóbulo inferior izquierdo sin variaciones. No se observa derrame pleural. Grandes vasos mediastínicos y corazón sin cambios. No se observan adenopatías hiliares o mediastínicas. Catéter de quimioterapia con extremo en tronco braquiocefálico. No se identifican lesiones óseas.
IMPRESIÓN DIAGNÓSTICA: Examen sin hallazgos sugerentes de diseminación secundaria en el tórax y sin cambios al comparar con estudio previo.